Tomografía computada de tórax

Hallazgos:
Aorta torácica permeable y de calibre conservado, sin engrosamientos parietales, hematoma intramural ni flap de disección. Orígenes de los troncos supraaórticos, tronco celíaco, arteria mesentérica superior, arteria mesentérica inferior y arterias renales permeables y de calibre normal. Como variante anatómica existe duplicación de ambas arterias renales. Placas de ateroma parcialmente calcificadas en cayado aórtico, aorta descendente y arterias coronarias. Corazón de tamaño normal. Pericardio sin alteraciones. Calcificaciones en el trayecto de las arterias coronarias. Árbol tráqueo-bronquial principal permeable. Pequeña banda atelectásica basal izquierda. No se observa focos de condensación ni derrame pleural. No se observa nódulos pulmonares sospechosos. No se identifica linfonodos mediastínicos mayores a 10 mm. No se observa lesiones traumáticas ni destructivas en el esqueleto óseo torácico.

Impresión diagnóstica:
Examen sin evidencias de síndrome aórtico agudo. Ateromatosis aorto-coronaria.